Hallazgos: No es posible descartar TEP con este examen sin uso de contraste. Traquea y bronquios principales permeables, de calibre conservado. Pulmones adecuadamente insuflados. No se observan focos de condensacion. Nodulo de 5 mm en el segmento basal lateral del LID. Nódulo en el segmento basal posterior del LID de 4 mm. Nódulo de 4 mm en el segmento apicoposterior del LSI. Grandes vasos mediastinicos de calibre conservado. La arteria pulmonar mide 29 mm, la aorta ascendente 25 mm y la descendente 22 mm. Corazon de tamaño normal. Pericardio y pleura sin alteraciones. No se observan linfonodos mediastinicos, hiliares ni parietales aumentados de tamaño. Estructura osea sin alteraciones. Tiroides de estructura heterogénea y con pequeñas calcificaciones tiroideas inespecificas.
Impresión diagnóstica: Nodulos pulmonares de naturaleza indeterminada. Los hallazgos descritos en la tiroides puede corresponder a una tiroiditis crónica.